Informe de TC de tórax
Hallazgos: Árbol tráqueo-bronquial principal permeable. Grandes vasos mediastínicos de trayecto y calibre normal. Tronco de arteria pulmonar mide 26 mm. Ateromatosis cálcica de la aorta y arterias coronarias. Corazón de tamaño normal. Enfermedad pulmonar intersticial caracterizada por, patrón reticular intralobulillar, bronquiectasias y bronquiolectasias por tracción. No se observa panalización. Este patrón esta distribuido periféricamente, subpleural, con predominio bibasal, bilateral. Además se observan áreas de enfisema centrolobulillar y nódulo sólido, periférico, de 5 mm en segmento anterior de LSI. No se observa derrame pleural. No se observa linfonodos mediastínicos aumentados de tamaño.
Impresión: Enfermedad pulmonar intersticial, con elementos de fibrosis. Puede corresponder a NSIP fibrosa o patrón atípico de UIP . Enfisema centrolobulillar. Nódulo pulmonar sólido, de naturaleza indeterminada.